Tomografía computada de tórax

Descripción de hallazgos:
En ambos lóbulos superiores se observan opacidades en vidrio esmerilado de distribución peribronquial y periférico, más destacado en el lóbulo superior izquierdo, que se asocian a engrosamiento intralobulillar. En las regiones medias y superiores se observan septos moderadamente engrosados y engrosamientos de paredes bronquiales. En las regiones medias del lóbulo superior derecho se observan opacidades en vidrio esmerilado que limitan algunos lobulillos y nódulos tenues no mayores de 4 mm y de distribución periférica. En las regiones inferiores destaca un derrame pleural bilateral, simétrico, asociado a leve condensación atelectásica en segmentos posteriores. Grandes vasos de configuración y calibre normal. Ateromatosis aórtica y de arterias coronarias. Calcificaciones en el plano valvular aórtico y de la válvula mitral. No se observan linfonodos hiliares o mediastínicos aumentados de tamaño. Corazón aumentado de tamaño a expensas principalmente de las cavidades izquierdas.

Impresión diagnóstica:
Si bien las alteraciones pulmonares visualizadas pueden estar dadas por toxicidad a amiodarona, se sugiere considerar la posibilidad de que están dadas por una insuficiencia cardíaca, a juzgar por la cardiomegalia, derrame pleural simétrico y septos engrosados.